TC de tórax
Hallazgos: Tráquea y bronquios principales permeables. Pulmones expandidos, no observo nódulos mayores de 4 mm. Leve dilatación cilíndrica de algunos bronquios subsegmentarios en el lóbulo medio y la língula. Atelectasia plana basal derecha. Corazón y vasos del mediastino de calibre y trayecto normal, finas calcificaciones aórticas y coronarias. Esófago torácico de características normales. Adenopatía para aórtica inferior derecha de 12 mm., a nivel del seno coronario, y varias adenopatías para aórticas y peri vertebrales más caudales, una paraortica derecha mide 16 mm de diámetro menor ( imagen 131) y otra paraortica izquierda 15 mm (img. 140). Adenopatía yugular inferior izquierda de 18 mm de diámetro menor (imagen 11). No observo derrame pleural ni pericárdico, tampoco lesiones óseas destructivas.
Impresión: Adenopatías peri aórticas peri vertebrales y en la región yugular inferior izquierda